Tomografía computada de tórax

Descripción de hallazgos:
Tráquea y vía aérea principal permeables. Pulmones adecuadamente insuflados, sin identificarse focos de condensación evidentes. En el pulmón izquierdo se identifican los siguientes nódulos: -Segmento anterior del lóbulo superior, de 2 mm. -Segmento ápico posterior del lóbulo superior, de 2 mm. En el pulmón derecho se identifican los siguientes nódulos: -segmento anterior del lóbulo superior, de 2 mm. -segmento lateral del lóbulo medio, de 2 mm. Grandes vasos mediastínicos de configuración habitual, silueta cardíaca de tamaño normal, sin evidenciarse derrame pericárdico. No se observa derrame pleural ni neumotórax. No se observan linfonodos mediastínicos aumentados de tamaño. Aorta torácica de calibre normal. Incidentalmente se identifican múltiples lesiones focales en parénquima hepático de aspecto metastásico. Masa de aspecto neoplásico en el páncreas. Adenopatías mesentéricas y peripancreáticas. Nódulo tiroideo derecho y calcificación en el izquierdo

Impresión:
Pequeños nódulos pulmonares bilaterales de aspecto indeterminado. Lesiones focales hepáticas. Lesión pancreática de aspecto neoplásico. Nódulo tiroideo.